TC de tórax

Hallazgos:
Tráquea y bronquios principales permeables. Nódulo aplanado de 4 mm en lóbulo medio (imagen 159). Bandas atelectásicas bibasales. Leve enfisema pulmonar, asociado a aumento de densidad parénquima en vidrio esmerilado en lóbulos superiores. Aorta torácica con moderada ateroma, estenosis crítica del origen de la arteria subclavia izquierda con buena representación del trayecto distal. Arteria pulmonar de calibre normal. No se demostró adenopatía mediastínicas. No hay derrame pleural ni pericárdico. En imágenes de abdomen superior se observa ateroma de la aorta abdominal, con estenosis significativa de la arteria mesentérica superior proximal.

Impresión diagnóstica:
Pequeño nódulo pulmonar indeterminado. Ateromatosis aórtica, estenosis crítica de la arteria subclavia izquierda, estenosis del origen de la mesentérica superior. Leve enfisema pulmonar asociado a signos de bronquiolitis respiratoria.